Informe de TC de tórax

Hallazgos:
Válvula aórtica tricúspide, con severa calcificación y engrosamiento de los de velos. Los diámetros de la raíz aórtica medidos en sístole (40% del ciclo R R) son: Anillo: Diámetros: 27,8 x 21,6 mm. Perímetro: 88 mm. Área: 5,05 cm². Distancia anillo - CD: 16 mm. Distancia anillo - Coronaria izquierda: 11 mm. Senos de Valsalva: 30 x 26,7 x 27,4 mm. Unión seno tubular: 21,7 mm. Diámetro máximo aorta ascendente tubular: 33,6 mm. Ángulo anillo - horizontal: 46°. Estimación de la mejor proyección de trabajo: Oblicua anterior derecha 9°, caudal 9°. Nótese origen anómalo de la arteria CD desde la porción tubular de la aorta ascendente, en el límite entre el seno de Valsalva derecho e izquierdo. Arco aórtico de calibre normal, secuencia convencional del origen de los troncos supraaórticos, ateroma con placas parcialmente calcificadas de superficie irregular en el arco. Ambas arterias subclavias tortuosas, permeables, sin placas significativas. En cuanto los accesos vasculares ilio femorales, existe calcificación severa de ambas arterias ilíacas comunes, y calcificación moderada de las ilíacas externas y femorales comunes. El diámetro mínimo a izquierda es de 7 mm en la ilíaca externa distal, y a derecha 8 mm en este mismo segmento.

Impresión:
Origen anómalo de arteria CD. Ateroma de la aorta y arterias ilíacas, con placas de superficie irregular a nivel del arco. Accesos vasculares ilíaco femorales de amplitud límite a izquierda, amplitud suficiente a derecha.